Informe de TC de tórax

Descripción de hallazgos:
Tráquea y bronquios fuentes permeables. Tubo traqueal con extremo distal a 37 mm de la carina. Derrame pleural bilateral leve a moderado, con densidad de agua, sin signos de loculación. Condensación - atelectasia que compromete la totalidad de los lóbulos inferiores, otros focos de condensación y vidrio esmerilado que comprometen los segmentos apical y posterior de los lóbulos superiores y lateral del lóbulo medio, dejando aireado sólo las regiones anteriores de los lóbulos superiores, segmento medial del lóbulo medio y língula. No se observa neumotórax. Grandes vasos mediastínicos de calibre conservado. Corazón de tamaño normal, no se observa derrame pericárdico. Cánulas de ECMO con extremos en vena cava superior y vena cava inferior. Sonda enteral avanzada a estómago. Catéteres centrales periféricos bilaterales con extremos en vena cava superior. No se identifica linfonodos mayores de 10 mm ni lesiones óseas.